Hallazgos: Tráquea y bronquios principales permeables. Parénquima pulmonar de volumen y arquitectura conservados, no se demostró masas o nódulos sospechosos. Mínimo enfisema pulmonar. Superficies pleurales, pericardio sin alteraciones. Corazón y grandes vasos mediastínicos de calibre y trayecto normal. No observo adenopatías mediastínicas. No hay lesiones destructivas en el esqueleto del tórax. La glándula tiroides exhibe una imagen nodular de baja densidad del lóbulo derecho que sugiere un nódulo tiroideo. Pequeña calcificación coronaria.
Impresión diagnóstica: Sin evidencia de adenopatías torácicas. Leve calcificación coronaria. Nódulo tiroideo derecho.